Hallazgos: Examen técnicamente adecuado, con buena opacificación de la arteria pulmonar y sus ramas. No se observan defectos de llene en el árbol arterial pulmonar compatibles con trombos. Tronco de la arteria pulmonar de 20 mm de diámetro. Relación VD/VI < 1. Ambos valores en rango normal. Grandes vasos mediastínicos sin alteraciones. Calcificaciones parietales aórticas. No se observan linfonodos mediastínicos aumentados de tamaño. Corazón de tamaño normal. Tenue engrosamiento pericárdico. Derrame pleural bilateral, mayor a izquierda, de leve mayor cuantía respecto al examen previo. Árbol traqueo-bronquial principal permeable. Tubo endotraqueal a 17 mm de la carina. Opacidad en banda en segmento apical del lóbulo superior derecho y nódulo parcialmente calcificado en el segmento basal anterior derecho, sin cambios. Sonda enteral cursando por esófago y cavidad gástrica. Esqueleto torácico sin lesiones.
Impresión: Examen sin evidencias de tromboembolismo pulmonar. Derrame pleural bilateral, mayor a izquierda, de leve mayor cuantía respecto al examen previo.